Tomografía computada de tórax

Hallazgos:
Examen técnicamente adecuado, con buena opacificación de la arteria pulmonar y sus ramas. No se observan defectos de llene en el árbol arterial pulmonar compatibles con trombos. Tronco de la arteria pulmonar de 29 mm de diámetro. Cámaras cardiacas de tamaño aumentado, con relación VD/VI < 1. Grandes vasos mediastínicos sin alteraciones. Ateromatosis del arco y aorta descendente. No se observan linfonodos mediastínicos aumentados de tamaño. Superficies pleurales y pericardio sin alteraciones. Árbol traqueo-bronquial principal permeable. No se observan imágenes de condensación. Nódulo sólido y de contornos lisos de 10 mm, en el segmento basal lateral del lóbulo inferior izquierdo. Bandas atelectásicas en ambas campos pulmonares, con predominio en los lóbulos inferiores. Tenue vidrio esmerilado en el lóbulo inferior derecho, inespecífico. Esqueleto torácico sin lesiones traumáticas ni infiltrativas evidentes.

Impresión diagnóstica:
Examen sin evidencias de tromboembolismo pulmonar. Nódulo pulmonar sólidoen el lóbulo inferior izquierdo, indeterminado. Controlar. Cardiomegalia. Bandas atelectásicas bilaterales.